TC de tórax

Descripción de hallazgos:
Tráquea y bronquios principales permeables. Tronco de la arteria pulmonar adecuadamente representado mediante inyección de contraste endovenoso, es de calibre normal, no presentando defectos de llene, su diámetro es de 20 mm. Las ramas intrapulmonares se ven de calibre normal, permeables. Condensación atelectásica de ambos lóbulos inferiores. Derrame pleural bilateral de moderada cuantía sin áreas de loculación. Silueta cardiaca de tamaño normal. Aorta no dilatada. En el parénquima pulmonar no se advierte signos de enfermedad intersticial, existe leve engrosamiento septal en las bases compatible con edema.

Impresión:
Signos de discreto edema intersticial. Derrame pleural bilateral con atelectasia basal asociada. No se demostró tromboembolismo ni sobrecarga del ventrículo derecho.